TOMOGRAFÍA COMPUTADA DE TÓRAX

DESCRIPCIÓN DE HALLAZGOS:
Tráquea y bronquios principales permeables. Engrosamiento parietal bronquial difuso. Ocupación endoluminal parcial del bronquio lobar inferior izquierdo por contenido hipodenso, probablemente mucoso. No se observan focos de condensación ni nódulos pulmonares de aspecto sospechoso. Atelectasia de morfología redonda de los segmentos basales del lóbulo inferior izquierdo y lingular periférica. Enfisema paraseptal sustancial y centrolobulillar confluente bilateral, mayor en lóbulos superiores. Derrame pleural izquierdo leve, de cuantía similar a estudio previo, asociado a engrosamiento liso difuso y leve realce de las hojas pleurales. Algunas burbujas de gas en el espesor del derrame, posiblemente secundarios a punción. No se observa derrame pleural derecho. Derrame pericárdico leve. Corazón aumentado de tamaño a expensas del VD y aurículas. Dilatación de vena cava inferior y venas hepáticas. Tronco pulmonar permeable, mide 32 mm de diámetro. Aorta permeable y de calibre conservado. Ateromatosis calcificada y no calcificada aórtica, coronaria y de vasos supraaórticos. No se identifican linfonodos mediastínicos, hiliares ni axilares aumentados de tamaño. No se observan lesiones óseas infiltrativas. Fracturas con signos de consolidación en evolución de quinto y sexto arcos costales anteriores izquierdos. Disminución del grosor parenquimatoso renal bilateral. Hígado de bordes romos y contornos nodulares, con leve aumento de tamaño del lóbulo caudado.

IMPRESIÓN:
Hidroneumotórax izquierdo de leve cuantía. Atelectasia del lóbulo inferior izquierdo. Enfisema pulmonar. Algunos signos de hipertensión pulmonar. Dilatación de aurícula izquierda. Derrame pericárdico leve. Ateromatosis aórtica, coronaria y de vasos supraaórticos. Algunos signos de daño hepático crónico. Fracturas costales izquierdas.